TC de tórax

Hallazgos:
Prótesis de la aorta ascendente permeable, con anillo situados en la unión sino tubular y en la aorta ascendente, con el segmento protésico levemente acodado, donde presenta un diámetro mínimo de 30 x 23 mm. Flap de disección conocido que se inicia distal al anillo protésico de la aorta ascendente, con extensión infradiafragmática, sin cambios. El lumen falso se observa permeable, con leve trombosis adyacente al área de anastomosis. Troncos supraaórticos permeables, sin evidencia de disección o estenosis. Tronco celíaco originado del lumen falso, sin cambios. Punto de reentrada en la aorta descendente visible a nivel del tronco celíaco. Medidas aórticas: Anillo aórtico: 27 x 22 mm. Porción sinusal 42 x 40 x 37 mm. Unión sinotubular 28 mm. Aorta ascendente distal a la prótesis: 40 x 40 mm. Arco aórtico 43 x 43 mm. Istmo 42 x 40 mm. Aorta descendente proximal 40 x 43 mm. Aorta descendente supradiafragmática 35 x 33 mm. Leve ateromatosis cálcica aórtica y de vasos supraaórticos. Tronco arteria pulmonar de calibre normal. Mide 26 mm a nivel de la bifurcación. Corazón de tamaño normal. Calcificaciones de vasos coronarios. No se observa derrame pleural ni pericárdico. Árbol traqueobronquial principal permeable. No se observan imágenes de condensación ni nódulos sospechosos. Tenues opacidades en vidrio esmerilado basales izquierdas, inespecíficas. Adenopatía paratraqueal inferior derecha de 11 mm, sin cambios. Esqueleto torácico sin lesiones de aspecto agresivo. Alambres de esternotomía alineados y continuas. Pequeña lesión lipomatosa intramuscular en el hombro izquierdo.

Impresión diagnóstica:
Control de disección aórtica Stanford A operada, con prótesis de aorta ascendente con leve acodadura, sin cambios significativos. Leve dilatación de la raíz aórtica, aorta ascendente, arco aórtico y aorta torácica descendente, sin cambios significativos. Resto del estudio sin cambios.